Hallazgos:
Examen técnicamente subóptimo, con falta de opacificación de ramas segmentarias basales para ambos lóbulos inferiores. Defectos de llene hacia ramas segmentarias basales izquierdas, que pueden corresponder a trombos o a artefacto de flujo. Tronco de la arteria pulmonar de 25 mm de diámetro. Cámaras cardiacas con relación VD/VI < 1. Cardiomegalia a expensas del ventrículo izquierdo. Grandes vasos mediastínicos de trayecto y calibre conservados. Placas calcificadas marginales del arco aórtico y aorta descendente. No se observan linfonodos mediastínicos aumentados de tamaño. Derrame pleural bilateral, moderado a derecha y leve a izquierda Pericardio sin alteraciones. Árbol traqueo-bronquial principal permeable. Pulmones hipoinsuflados. Engrosamineto peribroncovascular, más acentuado hacia los hilios, asociado a engrosamiento intersticial, que compromete mayormente ápices pulmonares, lo que traduce edema intersticial. Disminución de volumen de ambos lóbulos inferiores, asociado a opacidades en vidrio esmerilado confluentes, con algunas imágenes de relleno alveolar en el lóbulo medio. Esqueleto torácico sin lesiones traumáticas ni infiltrativas evidentes.

Impresión diagnóstica:
Estudio subóptimo para estudio de TEP hacia las bases. De los segmentos evaluables, no hay evidencia de tromboembolismo pulmonar. Signos de edema intersticial asociado a derrame pleural bilateral. Opacidades en vidrio esmerilado y relleno alveolar hacia lóbulo medio, que pudiese estar en contexto de congestión pulmonar de origen cardiaco.